TC de tórax
Descripción de hallazgos: Vía aérea principal permeable. No se observa focos de condensación ni nódulos pulmonares sospechosos. Pequeños nódulos pulmonares calcificados bilaterales benignos. Bandas atelectásicas bibasales. No se observa derrame pleural. Vasos mediastínicos permeables y de calibre normal. Corazón de tamaño normal. Pequeño foco hipodenso subendocárdico apical en el VI, con leve adelgazamiento parietal, de aspecto secuelar isquémico. No se observa derrame pericárdico. No se observa adenopatías. Calcificaciones mamarias derechas. No se observa lesiones óseas destructivas. Fractura del 10o y 11º arco costales derechos, con signos de consolidación en evolución.
Impresión: Sin evidencias de diseminación secundaria. Fracturas costales derechas.